Tomografía computada de tórax

Hallazgos:
tráquea y bronquios principales permeables. Campos pulmonares bien expandidos. Pequeñas imágenes cicatriciales en ambos ápices y ambas bases pulmonares. Corazón de tamaño normal. No hay derrame pericárdico. Arteria pulmonar de calibre normal. Numerosos defectos de llene compatibles con embolia pulmonar a nivel de ramas para ambos lóbulos inferiores , para la língula izquierda y lóbulo medio a derecha y ambos lóbulos superiores. El corazón derecho sin signos de sobrecarga.

Impresión:
embolia pulmonar con compromiso de ramas para lóbulos superiores, lóbulos inferiores , lóbulo medio y língula.